INFORME DE TC DE TÓRAX
DESCRIPCIÓN DE HALLAZGOS: Tráquea y bronquios principales permeables y de calibre conservado. No se observan nódulos pulmonares ni focos de condensación. Leve engrosamiento bronquial de lóbulos superiores. Discreto derrame pleural bilateral. Grandes vasos de configuración y calibre conservado. Corazón de tamaño normal. Engrosamiento pericárdico y leve derrame visible como un lóculo en la región anterior. No se observan línfonodos hiliares o mediastinicos aumentados de tamaño. Glándulas supra renales normales.
IMPRESIÓN DIAGNÓSTICA: Discreto derrame pleural y leve derrame pericárdico. Engrosamiento de paredes bronquiales que pueden estar dado por cambios inflamatorios de la vía aérea.